TC de tórax
Descripción de hallazgos: Importante disminución de volumen del campo pulmonar derecho, con engrosamiento pleural difuso a derecha, e imágenes de densidad calcica en la periferia, secundarias a pleurodesis. Lóculo de derrame pleural en la base derecha, sin cambios. La lesión pulmonar derecha no presenta cambios. Traquea y bronquios principales permeables. Pequeños nódulos pulmonares a izquierda, sin variaciones. No se han agregado nuevos nódulos pulmonares. Grandes vasos de configuración y calibre normal. Corazón de tamaño conservado. Linfonodos retrocrurales sin variaciones. Cateter de quimioterapia con su extremo distal en vena cava superior.
Impresión: Control Ca pulmonar, sin variaciones.